Informe de TC de tórax
Descripción de hallazgos: Se logra adecuado contraste a nivel de arteria pulmonar y ramas segmentarias. No se observan defectos de llene sugerentes de trombos. Arteria pulmonar a nivel de la bifurcación de calibre normal. Cámaras cardiacas de tamaño normal, sin desviación de septo y con relación VD/VI menor a 1. Árbol tráqueo-bronquial principal permeable. Conglomerado adenopático prevascular que comprime y desplaza la arteria carótida común izquierda, que en conjunto mide 46 mm. Adenopatias cervicales inferiores que desplazan el lóbulo tiroídeo izquierdo, cuyo mayor diámetro es de 23 mm. Resto de los grandes vasos mediastínicos de trayecto y calibre normal. Pulmones demuestran condensación atelectasia basal bilateral asociado a la presencia de derrame pleural bilateral. En cortes altos de abdomen se observa masa que reemplaza a la vesícula de 87 mm, con un drenaje biliar externo en rama derecha y un stent en vía biliar extrahepática. Aerobilia secundaria. Conglomerado adenopático en hilio hepático que en conjunto mide 58 mm. Líquido libre peritoneal perihepático. Conducto de Wirsung dilatado, no se observan signos de pancreatitis.
Impresión: Examen sin evidencias de tromboembolismo pulmonar. Condensación atelectásica bibasal asociado a derrame pleural bilateral. Adenopatías mediastínicas prevasculares y cervicales inferiores izquierdas.